HALLAZGOS:
Árbol traqueo-bronquial principal permeable. Atelectasias subsegmentarias en ambos lóbulos inferiores y língula. No se observan imágenes de condensación. Los nódulos pulmonares de hasta 3 mm en los segmentos basales posterior y lateral del LII no presenta cambios en su tamaño. No han aparecido nuevas lesiones. No se observa derrame pleural ni neumotórax. Persiste la falta de representación de vena yugular y subclavia izquierdas en forma parcial, que puede estar en contexto de trombosis crónica. Reservorio de quimioterapia en tejido subcutáneo de hemitórax izquierdo en posición antero-superior con catéter venoso subclavio izquierdo con extremo en vena cava superior. Tronco de la arteria pulmonar de calibre conservado y permeable. Corazón de tamaño conservado. Prótesis valvular mitral. Calcificaciones en arterias coronarias. Linfonodos mediastínicos de tamaño normal. Cambios quirúrgicos en esófago distal. Alambres de estereotomía indemnes. Clips quirúrgicos en mediastino anterior. Tiroides aumentada de tamaño. Esqueleto toráxico sin lesiones agresivas.

IMPRESIÓN:
Pequeños nódulos pulmonares izquierdos de naturaleza indeterminada, estables en tamaño. Trombosis crónica de venas yugular y subclavia izquierdas. Bocio.